TC DE TÓRAX
HALLAZGOS: Árbol traqueo-bronquial principal permeable. Ya no se identifica el nódulo de 4 mm en segmento posterior del lóbulo superior derecho. Nódulo de 3 mm en segmento lingular superior (imagen 166), de menor tamaño que en el estudio previo (medía 7 mm). Dos nódulos en vidrio esmerilado de 5 mm en el segmento apical del lóbulo superior derecho ( imágenes 63 y 84), sin cambios. No han aparecido nuevos nódulos. No se observa imágenes de condensación. Superficies pleurales y pericardio sin alteraciones. Adenopatía paratraqueal inferior derecha de 10 mm, sin cambios. Esqueleto torácico sin lesiones óseas traumáticas ni destructivas. Nódulo tiroideo izquierdo parcialmente calcificado, también sin cambios. Reservorio de quimioterapia en los planos superficiales al músculo pectoral derecho, con el catéter con el extremo distal en la aurícula derecha.
IMPRESIÓN: Control de nódulos pulmonares bilaterales, con resolución de uno del lóbulo superior derecho y otro de significativo menor tamaño en lóbulo superior izquierdo. El resto del examen no muestra variaciones significativas.